Hallazgos:
Examen técnicamente adecuado, con buena opacificación de la arteria pulmonar y sus ramas principales. No se observan defectos de llene en el árbol arterial pulmonar compatibles con trombos. Tronco de la arteria pulmonar de 28 mm de diámetro. Cámaras cardiacas de tamaño conservado, con relación VD/VI menor a 1. Leve derrame pericárdico. Ateromatosis coronaria. El resto de los grandes vasos mediastínicos de calibre conservados. No se observan linfonodos mediastínicos, hiliares ni axilares aumentados de tamaño. Linfonodo hiliar izquierdo calcificado. Severo derrame pleural derecho y de leve cuantía a izquierda. Árbol traqueo-bronquial principal permeable. Atelectasia pasiva de los segmento basales de lóbulos inferiores, mayor a derecha. En el esqueleto torácico no se observan lesiones óseas destructivas. Cambios degenerativos dorsales. Colecistolitiasis y nódulo suprarrenal derecho ya conocidos.

Impresión:
Examen sin evidencias de tromboembolismo pulmonar. Derrame pleural bilateral, de severa cuantía a derecha y leve a izquierda. Leve derrame pericárdico. Resto sin cambios.